TC de tórax
Hallazgos: Tráquea y bronquios de calibre normal, permeables. Moderado engrosamiento intersticial periférico y peribroncovascular bilateral liso. No se identifica áreas de condensación ni nódulos sospechosos. Derrame pleural bilateral leve a moderado. Atelectasia de segmentos basales posteriores adyacentes Corazón de tamaño conservado. Calcificación en arterias coronarias. Mínima cantidad de líquido pericárdico. Arteria pulmonar y aorta de calibre normal. Calcificaciones parietales aórticas. Adenopatía paratraqueal superior derecha de 18 mm. No se identifica lesiones óseas destructivas. Cambios en áreas de la columna dorsal. Osteopenia difusa. Secuelas de fracturas costales bilaterales. Signos de edema del tejido adiposo subcutáneo de la pared toracoabdominal. Signos de daño hepático crónico con hipertensión portal, caracterizada por circulación colateral y moderada ascitis.
Impresión: Hallazgos compatibles con edema pulmonar. Derrame pleural bilateral. Ateromatosis aorto- coronaria. Adenopatía paratraqueal superior derecha, inespecífica.